TOMOGRAFÍA COMPUTADA DE TÓRAX
HALLAZGOS: Árbol traqueo-bronquial principal permeable. Enfisema centrolobulillar de predominio en lóbulos superiores y bullas apicales bilaterales de hasta 20 mm. No se observa condensación ni nódulos. Superficies pleurales y pericardio sin alteraciones. Corazón de tamaño normal. Grandes vasos mediastínicos de trayecto y calibre normales. No se observan linfonodos mediastínicos aumentados de tamaño. Fractura del arco anterior de la cuarta costilla derecha, levemente desplazada.
IMPRESIÓN DIAGNÓSTICA: Enfisema pulmonar. Bullas apicales. Fractura costal derecha.